Tomografía computada de tórax

Descripción de hallazgos:
Árbol traqueo-bronquial principal permeable. Secreciones traqueales. Engrosamiento bronquial leve. Pulmones de volumen normal, con opacidades lineales irregulares y en vidrio esmerilado de predominio basal y periférico, que persisten en adquisiciones en prono. Superficies pleurales y pericardio sin alteraciones. Corazón de tamaño normal. Calcificaciones en el plano valvular mitral y aórtico. Grandes vasos mediastínicos de calibre normal. Ateromatosis aórtica y de arterias coronarias. No se observan linfonodos mediastínicos aumentados de tamaño. Hernia hiatal por deslizamiento. Esqueleto torácico sin lesiones traumáticas ni infiltrativas evidentes. Nódulo tiroídeo derecho parcialmente calcificado de 6 mm.

Impresión:
Opacidades lineales y vidrio esmerilado bibasales sugerentes de enfermedad pulmonar difusa, posiblemente en contexto de enfermedad de base. Ateromatosis aórtica y de arterias coronarias. Hernia hiatal. Nódulo tiroideo derecho.